Descripción de hallazgos: Tráquea y bronquios principales permeables. Múltiples nódulos pulmonares sólidos bilaterales de distribución al azar, que han aumentado en número y tamaño respecto a examen previo. A modo de ejemplo, el nódulo del segmento apical del lóbulo superior derecho mide 20 mm (previo 15 mm), el del segmento basal lateral del lóbulo inferior derecho mide 17 mm (previo 15 mm) y el del segmento basal lateral del lóbulo inferior izquierdo mide 19 mm (previo 10 mm), el del segmento basal posterior del lóbulo inferior izquierdo de mayor tamaño que en examen previo, actualmente mide 27 mm en su eje mayor (previamente medía 22 mm), en estrecho contacto con la pleural y el diafragma, sin un claro plano de clivaje con este último. No se observa derrame pleural ni neumotórax. Grandes vasos mediastínicos de calibre y trayecto conservados, con placas de ateroma calcificadas parietales aórticas. Corazón de tamaño normal. Calcificaciones en arterias coronarias. Linfonodos mediastínicos prevasculares, paratraqueales superiores e inferiores bilaterales, paraaórticos e hiliares bilaterales levemente aumentados de tamaño, sin cambios. Nódulo hipodenso tiroideo derecho de 6 mm.
Impresión: Nódulos pulmonares bilaterales compatibles con implantes secundarios, de mayor tamaño y número que en examen previo. Linfonodos mediastínicos e hiliares bilaterales levemente aumentados de tamaño. Ateromatosis cálcica aórtica y de arterias coronarias. Pequeño nódulo tiroideo derecho.